INFORME DE TC DE TÓRAX

DESCRIPCIÓN DE HALLAZGOS:
Tráquea y bronquios principales permeables. Algunas imágenes nodulares traqueales con aspecto de secreciones adheridas. No se observan focos de condensación. Nódulo de 4 mm en la língula (Imagen 171). Dos nódulos calcificados menores a 4 mm en el lóbulo inferior izquierdo (Imagen 184). Pleural y pericardio sin alteraciones. Corazón de tamaño normal. Grandes vasos mediastínicos de calibre y trayecto normales. Adenopatías cervicales inferiores especialmente a derecha y axilares bilaterales de hasta 44 mm. No se identifican lesiones óseas destructivas.

IMPRESIÓN DIAGNÓSTICA:
Nódulo pulmonar lingular de naturaleza indeterminada. Adenopatías cervicales y axilares bilaterales.